Hallazgos: Árbol traqueo-bronquial principal permeable. Pulmones adecuadamente insuflados, sin imágenes de condensación ni nódulos. Superficies pleurales y pericardio sin alteraciones. Corazón de tamaño normal. Grandes vasos mediastínicos de trayecto y calibre normales. No se observa linfonodos mediastínicos aumentados de tamaño. Esqueleto torácico sin lesiones traumáticas ni destructivas. Cambios degenerativos de la columna dorsal. Pequeña de hernia de Bochdalek derecha, sin signos de complicación. Lesión focal hepática en el segmento VIII, con aspecto de hemangioma.
Impresión: Sin hallazgos de significado patológico.